DESCRIPCIÓN DE HALLAZGOS: Dilatación y tortuosidad de las arterias bronquiales, Tráquea y vía aérea principal permeables. Enfisema paraseptal y centrolobulillar en ambos lobulos superiores. Opacidades en vidrio esmerilado perifericas en ambos pulmones, asociadas a opacidades reticulares y pequeños quistes, de predominio periférico, sin un claro gradiente ápico basal. En ambos lobulos inferiores, medio y lobulo superior izquierdo se observa además escasas imágenes en vidrio esmerilado de distribución central peribroncovascular. Nódulo pulmonar de 5 mm. en el segmento superior del lóbulo inferior derecho. Nódulo pulmonar de 3 mm. en el mismo segmento. Nódulos pulmonares de 5 y 6 mm. en relación a la cisura mayor izquierda. Corazón de tamaño normal. Relación VD/VI menor a 1. Calcificación de arteria coronaria izquierda. Adecuada opacificación del tronco de la arteria pulmonar, que mide 23 mm. de diámetro. No se observan defectos de llenado sugerentes de trombos en ramas lobares, segmentarias o subsegmentarias. Adenopatías hiliares bilaterales de hasta 18 mm. a derecha. Linfonodos mediastínicos de tamaño dentro de límite normal.
IMPRESIÓN: Enfisema pulmonar. Las densidades reticulares y vidrio esmerilado de distribución periférica son compatibles con enfermedad pulmonar asociada al tabaco (neumonia descamativa). Las opacidades en vidrio esmerilado de distribución central peribroncovascular posiblemente corresponden a sangre aspirada. Dilatación de arterias bronquiales. Pequeños nódulos pulmonares bilaterales de naturaleza indeterminada.